Tomografía computada de tórax
Hallazgos: Árbol tráqueo-bronquial principal permeable. Extensos focos de condensación de ambos lóbulos inferiores. No se observa derrame pleural. No se observa linfonodos mediastínicos aumentados de tamaño. Corazón aumentado de tamaño, dilatacion de cavidades derechas. Tronco de la arteria pulmonar de calibre normal. Aorta de calibre y trayecto normal. Sonda enteral por esófago torácico con extremo distal dirigido al abdomen. Vía venosa bilateral, con extremo distal una en cava superior y otra en ventrículo derecho. No observo neumotórax.
Impresión: Extensos focos de condensación de ambos lóbulos inferiores. Cardiomegalia, dilatación de cavidades derechas.